Hallazgos: Tráquea y bronquios principales permeables. Engrosamiento bronquial difuso de predominio en lóbulos inferiores. No se identifican imágenes de condensación ni nódulos pulmonares sospechosos. Pequeños granulomas calcificados bilaterales. Atelectasias subsegmentarias bibasales, algo mayores a derecha. Dilatación del tronco de la arteria pulmonar, mide 34 mm, con relación AP/Ao mayor de 1. Placas ateromatosas calcificadas en aorta y de vasos supraaórticos. No se observa derrame pericárdico ni pleural. Corazón aumentado de tamaño. Extensas calcificaciones en el plano del anillo mitral, en vasos coronarios y escasas en el plano valvular aórtico. Linfonodo paratraqueal inferior derecho de 11 mm y uno subcarinal con centro graso de 16 mm. Esqueleto torácico sin lesiones infiltrativas evidentes. Aumento difuso de tamaño de la glándula tiroides. Catéteres venosos derecho e izquierdo, con extremo distal en vena cava superior. Sonda enteral con extremo distal avanzado al abdomen. En segmentos visibles del abdomen se identifica dilatación de la vía biliar con escaso contenido denso en porción declive de la vía biliar extrahepática. Atrofia renal bilateral. Extensas calcificaciones en vasos arteriales abdominales.
Impresión diagnóstica: Dilatación del tronco de arteria pulmonar, que puede reflejar la hipertensión pulmonar. Ateromatosis aortocoronaria y de vasos supraaórticos. Adenopatías mediastínicas inespecíficas. Leve cardiomegalia, con extensa calcificación del anillo valvular mitral. Bocio. Dilatación de la vía biliar, con contenido denso en vía biliar extrahepática que pudiera corresponder a barro biliar o microlitiasis. Considerar evaluar en forma dirigida. Atrofia renal bilateral.